TC DE TÓRAX
DESCRIPCIÓN DE HALLAZGOS: La opacidad triangular de 5 mm en el lóbulo medio permanece estable (imagen 100) los tres nódulos en relación a banda parenquimatosa en el segmento basal lateral del lóbulo inferior izquierdo tampoco han variado significativamente (imagen 115). No se observan nuevos nódulos pulmonares. Mínimo enfisema pulmonar. Persisten linfonodos mediastínicos prominentes, el de mayor tamaño en la región subaórtica, que mide 11 mm, no ha cambiado significativamente. Corazón de tamaño conservado. Calcificaciones en el plano de la válvula aórtica y mitral. Calcificaciones coronarias. No observo lesiones óseas sospechosas. Reservorio subcutáneo de quimioterapia con extremo distal de catéter en vena cava superior.
IMPRESIÓN DIAGNÓSTICA: Pequeños nódulos pulmonares indeterminados, que han permanecido estables. Adenopatía mediastínica también estable. Signos de posible valvulopatía mitral y aórtica. Ateromatosis aorto-coronaria.